Descripción de hallazgos:
Ya no es visible el absceso pulmonar en lóbulo inferior derecho descrito en examen previo. Persiste condensación de lóbulo medio y segmentos presentes del lóbulo inferior derecho. Opacidades en vidrio esmerilado y zonas de relleno alveolar parcheadas en ambos lóbulos superiores e inferior izquierdo, asociado a compromiso intersticial caracterizado por engrosamiento septal. Moderado derrame pleural derecho con burbujas de gas en zonas no dependientes, sugerente de organización, asociado a leve neumotórax ipsilateral con dos tubos de drenaje pleural, uno con extremo en tercio medio y el otro en región apical. Persiste de similares características leve derrame pleural izquierdo con atelectasias subsegmentarias basales. Tráquea y bronquios principales permeable. Tubo endotraqueal con extremo a 1,2 cm de la carina. Aorta y arteria pulmonar permeables y de calibre normal. Vía venosa central yugular izquierda con extremo en vena cava superior. Adenopatías mediastínicas sin variaciones significativas. Corazón de tamaño normal. Leve derrame pericárdico. Leve enfisema de pared torácica anterior.

Impresión:
Control de lobectomia de LID, actualmente con hidroneumotorax derecho de moderada cuantia que dada sus caracteristicas pudiera corresponder a empiema con signos de organización. Leve derrame pleural izquierdo. Tubos de drenaje en cavidad pleural derecha. Opacidades parenquimatosas en vidrio esmerilado y áreas de relleno alveolar pudiera ser de origen inflamatorio-infeccioso o a edema intersticial. Leve enfisema de pared torácica derecha.